TC de tórax

Hallazgos:
Traquea y vía aérea central permeables, de calibre normales. En el segmento posterior del lóbulo superior derecho hay un nódulo periférico de 6 mm (imagen 36) en segmento anterior de este mismo lóbulo hay un nódulo de 4.5 mm (imagen 45). Nódulo cisural ovalado a derecha, de 6 mm (imagen 76). Nódulo cisural del lóbulo inferior derecho, de 4 mm (imagen 82). Múltiples nódulos calcificados y opacidades subpleurales bilaterales. Aorta y arteria pulmonar de calibre normales. Corazón de tamaño normal. Calcificaciones coronarias. Ganglios calcificados en hilio pulmonar derecho. No observo derrame pleural ni pericárdico. No observo adenopatías mediastínicas o hiliares.

Impresión:
Múltiples nódulos pulmonares de aspecto indeterminado. Ateromatosis coronaria.